TC de tórax
Hallazgos: Tráquea y vía aérea central permeables. Persiste una opacidad en banda de límites espiculados, asociado a patrón micronodular en el lóbulo superior derecho, que no ha variado significativamente. Se ha retirado el tubo traqueal, la tráquea presenta secreciones adosadas a su pared lateral derecha, que no obstruyen el lumen. Ya no es visible el neumotórax izquierdo. Persistes sin variación enfisema pulmonar. Nódulo alargado en el segmento anterior del lóbulo inferior derecho, parcialmente calcificado con aspecto de un broncocele. Derrame pleural bilateral de leve cuantía, sin evidencias de encapsulamiento. Vía venosa central yugular derecha con extremo distal en vena cava superior. Corazón y vasos del mediastino de calibre y trayecto normal, sonda enteral por esófago torácico con extremo distal dirigido al abdomen. No observo adenopatías mediastínicas. Leve engrosamiento del pericardio. No observo lesiones óseas.
Impresión: Persiste de imagen de un bronquiocele del lóbulo inferior derecho, opacidad en banda del lóbulo superior derecho con algunos micromódulos asociados, probablemente residuales. Disminución del derrame pleural bilateral. Enfisema pulmonar leve. Ya no es visible el enfisema de partes blandas ni el neumotórax descrito en estudio previo. Secreciones ocupando parcialmente el lumen traqueal.